Tomografía computada de tórax

Descripción de hallazgos:
Adecuado contraste de la arteria pulmonar y sus ramas principales. No se observa defectos de llene sugerentes de trombos. Tronco arteria pulmonar de calibre normal, mide 29 mm. Leve aumento de tamaño del VI hasta 53 mm. Severo derrame pericárdico, con densidad de agua. El pericardio se encuentra engrosado de forma difusa. Linfonodos mediastínicos prevasculares, paratraqueales inferiores derechos, subaórticos, paracardíacos derechos e hiliares derechos aumentados de tamaño hasta 14 mm. Derrame pleural bilateral moderado. Vía aérea principal permeable. Masa mal delimitada aparentemente en el mediastino anterior derecho, en el espesor del tejido adiposo paracardíaco, que aparentemente infiltra el segmento anterior del lóbulo superior derecho, abomba la cisura menor y el parénquima del segmento medial del lóbulo medio y determina compresión de estructuras broncovasculares. Contacta el pericardio y la pared torácica a derecha, sin identificarse un claro plano de clivaje adiposo entre la masa y estas estructuras. Atelectasia de los segmentos basales posteriores de los lóbulos inferiores. No se identifica nódulos pulmonares mayores de 5 mm. Esqueleto torácico sin lesiones infiltrativas.

Impresión diagnóstica:
Sin evidencia de tromboembolismo pulmonar. Masa mediastínica anterior de aspecto neoplásico. Derrame pleural bilateral moderado y severo derrame pericárdico. Adenopatías hiliares derechas y mediastínicas.